TOMOGRAFÍA COMPUTADA DE TÓRAX
HALLAZGOS: Vía aérea principal permeable, de paredes engrosadas. Algunas bronquiectasias y bronquiolectasias bilaterales. Opacidades en vidrio esmerilado parchado y parte bandas densas peribroncovasculares y pequeño focos de ocupación del espacio aéreo, de predominio en lóbulos superiores, LM y língula, que determinan escasa retracción parenquimatosa y disminución de volumen pulmonar. Han desaparecido los numerosos nódulos cavitados que se observa en el estudio anterior. Actualmente se observan un nódulo sólido de 11 mm en el LID (antes 8 mm)(im 55), y otro de 14 mm en el LID (im 74). Destaca también una opacidad focal irregular de 18 mm en el segmento apical del LII (im 75), no presente en examen previo. El resto ha sido reemplazado por opacidades irregulares, de aspecto residual. Persiste tenue patrón en mosaico bilateral que se acentúa en adquisiciones espirativas, mayor en lóbulos inferiores. No se observa derrame pleural. No se observa adenopatías mediastínicas ni hiliares. Esqueleto torácico sin lesiones destructivas. Bazo de tamaño disminuido, sin cambios. Nódulo denso de 3 mm en el riñón izquierdo, sin cambios significativos.
IMPRESIÓN: Signos de bronquiolitis constrictiva, sin cambios significativos. Los focos de vidrio esmerilado y de relleno alveolar peribroncovascular sugiere un compromiso inflamatorio e infeccioso. Algunos de los nódulos visibles en este estudio posiblemente se encuentran en el mismo contexto.